Hallazgos: Múltiples nódulos pulmonares bilaterales de distintos tamaños compatibles con metástasis. Se miden los nódulos de mayor tamaño ubicados en los siguientes segmentos: Segmento Medida (mm) Medial del lóbulo inferior derecho 10 Superior del lóbulo inferior izquierdo 13 Antero medial del lóbulo inferior izquierdo 14 Traquea y bronquios permeables y de calibre normal. Superficies pleurales normales. Grandes vasos de configuración y calibre conservados. Placas de ateroma en la aorta. Corazón de tamaño normal. Linfonodos mediastínicos sin alteraciones.
Impresión: Metástasis pulmonares.